Informe de TC de tórax

Hallazgos:
Árbol traqueo-bronquial principal permeable. Pulmones adecuadamente insuflados, no se observa imágenes de condensación. Opacidades reticulares bilaterales de predominio basal. Tres pequeños nódulos sólidos de 2- 3 mm en segmento lateral del lóbulo medio (imagen 150,173) y nódulo de 5 mm en vidrio esmerilado en segmento lingular (imagen 195). Pequeña area de atenuación en vidrio esmerilado inespecífica en el segmento medial del lóbulo medio (imagen 169). Superficies pleurales y pericardio sin alteraciones. Corazón aumentado de tamaño. Grandes vasos mediastínicos de trayecto y calibre normales. No se observan linfonodos mediastínicos aumentados de tamaño. Esqueleto torácico sin lesiones traumáticas ni infiltrativas evidentes.

Impresión:
Nódulos pulmonares bilaterales de naturaleza indeterminada.